Descripción de hallazgos:
Vía aérea principal permeable. No se observa focos de condensación ni nódulos pulmonares de carácter sospechoso. Pequeños nódulos pulmonares calcificados bilaterales, benignos. Grandes vasos mediastínicos de calibre normal. Placas de ateroma predominantemente hipodensas en aorta descendente y origen de arteria subclavia izquierda, no obstructivas. Corazón de tamaño normal, calcificaciones en arterias coronarias. No se observa derrame pericárdico. Tampoco derrame pleural. Linfonodos mediastínicos normales. Sin lesiones óseas de carácter agresivo.

Impresión:
Sin evidencia de diseminación secundaria. Ateromatosis aortocoronaria.